Informe de TC de tórax
Hallazgos: Tráquea y bronquios permeables y de calibre normal. Severo enfisema pulmonar centrolobulillar y paraseptal con bulas bilaterales. Persiste condensación en el lóbulo inferior derecho. Leve condensación basal subpleural izquierda. Leve derrame pleural bilateral. Ateromatosis aórtica y coronaria. Placa de ateroma ulcerada en la aorta descendente. Corazón de tamaño normal. Persiste la presencia de adenopatías mediastínicas. Con contraste endovenoso se han hecho evidentes adenopatías hiliares derechas, la mayor de ellas en la región hiliar superior derecha de 2,4 cm. Adenopatías axilares bilaterales.
Impresión diagnóstica: Enfisema pulmonar. Leve derrame pleural bilateral. Condensación en el lóbulo inferior derecho y discreto en la región basal izquierda. Adenopatías mediastínicas, hiliares y axilares. Arterosclerosis aórtica y de arterias coronarias.